INFORME DE TC DE TÓRAX

DESCRIPCIÓN DE HALLAZGOS:
Aorta torácica de calibre y trayecto conservados en todos sus segmentos, no se identifica flap de disección, trombo mural ni úlceras penetrantes. Tronco arteria pulmonar de calibre normal. Corazón de tamaño conservado. No se identifican linfonodos aumentado de tamaño. Superficie pleural y pericardica sin alteraciones. Árbol traqueobronquial principal permeable. Pulmones adecuadamente insuflados, sin imágenes de condensación ni nódulos de aspecto sospechoso. Esqueleto torácico sin lesiones.

IMPRESIÓN:
Estudio sin evidencia de síndrome aórtico agudo.